TC de tórax
Hallazgos: Dilatación aneurismática de la raíz aórtica y aorta ascendente, con pérdida de la diferenciación de la unión sinotubular. Persiste flap de disección en la arteria mesentérica superior. Pequeño saliente de perfil en aorta descendente, a la altura del seno coronario, posiblemente por placa ateromatosa ulcerada, de menor tamaño que estudio previo. Algunas placas de ateroma parcialmente calcificadas aórticas y en arterias coronarias. Placa no calcificada de bordes regulares en la aorta ascendente, sin cambios. Medidas de la aorta: Segmento Medida (mm) Anillo valvular aórtico 27 x 17 Porción sinusal 47 x 46 x 44 Unión sino-tubular 42 x 42 Aorta ascendente 40 x 38 Arco aórtico transverso 28 x 31 Istmo 24 x 23 Aorta descendente 27 x 24 Aorta a la altura del tronco celíaco 22 x 21 Aorta a la altura de la arteria mesentérica superior 20 x 17 Aorta a la altura de las arterias renales 17 x 15 Aorta infrarrenal 16 x 16 Tronco de la arteria pulmonar de 20 mm de diámetro. Corazón de tamaño normal. Linfonodos mediastínicos de tamaño normal. Pequeños linfonodos hiliares derechos de hasta 7 mm. Superficies pleurales y pericardio sin alteraciones. Árbol traqueo-bronquial principal permeable. No se observa un foco de condensación. Nódulos pulmonares derechos menores de 4 mm (imagen 90 y 132), sin cambios. Nódulos tiroideos hipodensos bilaterales, el mayor a derecha mide 7 mm. Esqueleto torácico sin lesiones traumáticas ni destructivas. Disminución difusa de la densidad hepática. Foco de adelgazamiento del parénquima en el riñón izquierdo de aspecto cicatricial. Quistes renales bilaterales de aspecto simple de hasta 15 mm.
Impresión: Dilatación de raíz aórtica y aorta ascendente, estable respecto a estudio previo. Flap de disección de la arteria mesentérica superior, sin cambios respecto a estudio previo. Nódulos pulmonares derechos, sin cambios. Ateromatosis aórtico-coronaria. Esteatosis hepática difusa. Quistes renales bilaterales. Cicatriz renal izquierda.